Descripción de hallazgos: Adecuada atenuación de medio de contraste del tronco pulmonar y sus ramas segmentarias. El tronco pulmonar se observa permeable, y de calibre conservado. No se observan defectos de llenado en las ramas principales pulmonares ni segmentarias. Aorta permeable y de calibre conservado. Corazón con leve dilatación del VI, adecuada relación VD/VI. No se identifican linfonodos mediastínicos, hiliares ni axilares aumentadas de tamaño. Tráquea y bronquios principales permeables. No se observan focos de condensación. Nódulo sólido de 4 mm localizado en el segmento anterior del lóbulo inferior derecho (imagen 206). Otro nódulo de 4 mm localizado en el segmento basal posterior del lóbulo inferior izquierdo (imagen 226). Se observan otros nódulos bilaterales subpleurales y cisurales, menores de 5 mm. No se observa derrame pleural ni pericárdico. No se identifican lesiones óseas traumáticas ni infiltrativas. Lesión de aspecto quístico renal izquierda de 12 mm.
Impresión: Examen sin evidencia de tromboembolismo pulmonar. Pequeños nódulos pulmonares bilaterales, inespecíficos. Leve dilatación del VI.